Hallazgos: Árbol traqueo-bronquial principal permeable. Signos de lobectomía inferior izquierda. No han aparecido focos de condensación ni nódulos pulmonares sospechosos. Algunas opacidades poligonales periféricas en el pulmón izquierdo, de aspecto residual, sin cambios. Dilatación de estructuras vasculares pulmonares de la base izquierda, especialmente venosas. Grandes vasos mediastínicos permeables y de calibre normal. No se ha modificado la leve dilatación de arterias bronquiales. Corazón de tamaño normal. Leve cantidad líquido pericárdico. Mínimo engrosamiento pleural basal izquierdo residual. No se observan linfonodos mediastínicos aumentados de tamaño. Esqueleto torácico sin evidencia lesiones traumáticas ni destructivas. la lesión no esclerótica de la cabeza humeral derecha, de aspecto no agresivo. Persiste sin cambios la pequeña calcificación de la región mamaria izquierda. Glándula tiroides pequeña, heterogénea.
Impresión: Examen sin evidencia de recidiva en el tórax.